TC DE TÓRAX

HALLAZGOS:
Árbol tráqueo-bronquial principal permeable, con bronquiectasias cilíndricas de predominio en lóbulo superior derecho. Parénquima pulmonar con imágenes de retículo intralobulillar y bonquiolectasias por tracción difusas, de predominio periférico y en ambas bases. Sin panalización. Sin cambios en comparación a examen previo. Quistes aislados bilaterales. No se observa derrame pleural. Algunas adenopatías mediastínicas paratraqueales derechas inferiores sin cambios significativos en comparación a examen previo. Grandes vasos mediastínicos de trayecto y calibre normal. Placas ateromatosas calcificadas aórticas y coronarias. Corazón de tamaño normal. Hígado de bordes discretamente nodulares. Vesícula biliar con calcificaciones parietales. Tiroides aumentada de tamaño y con extensión al mediastino superior.

IMPRESIÓN:
Enfermedad pulmonar difusa fibrosa de patrón inconsistente con UIP, morfológicamente estable en comparación a examen previo. Adenopatías mediastinicas , sin cambios significativos en comparación a examen previo. Ateromatosis aórtica y coronaria. Bocio con extensión intratorácica.